TC de tórax
Descripción de hallazgos: Adecuado contraste a nivel de arteria pulmonar y ramas segmentarias. Se observa defecto de llene central sugerente de tromboembolismo agudo en arteria segmentaria del segmento anterior del lóbulo superior derecho y a nivel del segmento basal anteromedial del LII. Arteria pulmonar a nivel de la bifurcación de calibre normal. Cámaras cardiacas de tamaño normal, sin desviación de septo y con relación VD/VI menor a 1. Grandes vasos mediastínicos de trayecto y calibre normal. Árbol tráqueo-bronquial principal permeable. Pulmones bien insuflados, sin imágenes de condensación ni nódulos. Leve derrame pleural derecho, asociado con atelectasia pasiva del lóbulo inferior. No se observa linfonodos mediastínicos aumentados de tamaño.
Impresión diagnóstica: Tromboembolismo pulmonar agudo del segmento anterior del lóbulo superior derecho y del segmento basal anteromedial del lóbulo inferior izquierdo, sin signos de sobrecarga del VD. Leve derrame pleural derecho.